INFORME DE TC DE TÓRAX
HALLAZGOS: Examen técnicamente adecuado, con buena opacificación de la arteria pulmonar y sus ramas. Se identifican defectos de llene en periféricos en las ramas de la arteria pulmonar para el lóbulo inferior izquierdo y para los segmentos posterior del lóbulo superior y superior del lóbulo inferior derechos, sugerentes de trombos crónicos. Se observa además defecto de llene central, compatible con trombo agudo, en una rama subsegmentaria basal posterior del lóbulo inferior derecho. Finas bandas trombóticas en ambas arterias pulmonares principales. Prominencia del tronco de la arteria pulmonar, de 30 mm de diámetro. Cámaras cardiacas de tamaño conservado, con relación VD/VI < 1. Grandes vasos mediastínicos sin alteraciones. No se observan linfonodos mediastínicos aumentados de tamaño. Superficies pleurales y pericardio sin alteraciones. Árbol traqueo-bronquial principal permeable. Pulmones sin imágenes de condensación ni nódulos sospechosos mayores de 6 mm. Esqueleto torácico sin lesiones traumáticas ni infiltrativas evidentes.
IMPRESIÓN: Hallazgos compatibles con tromboembolismo pulmonar, de tipo crónico reagudizado.